Tomografía computada de tórax

Hallazgos:
Vía aérea principal permeable. No se observa focos de condensación ni nódulos sospechosos. Leve enfisema pulmonar paraseptal y centroacinar. Atelectasia parcial de los lóbulos inferiores, mayor a izquierda. Leve derrame pleural a izquierda. Glándula tiroides aumentada de tamaño, con nódulos bilaterales, destacando un nódulo izquierda que se extiende al mediastino superior y determina compresión y desplazamiento hacia la derecha de la tráquea. Grandes vasos mediastínicos permeables. Placas de ateroma parcialmente calcificadas parietales aórticas y en el origen de los troncos supraaórticos. Corazón de tamaño normal. Calcificaciones en arterias coronarias. No se observa derrame pericárdico. Adenopatía paracardíaca derecha de 11 mm. Sonda enteral avanzada a abdomen. Catéteres centrales periféricos, el derecho con extremo en vena cava superior y el izquierdo con extremo en vena innominada. Sin lesiones óseas de carácter agresivo.

Impresión:
Derrame pleural leve a izquierda. Adenopatía paracardíaca derecha. Enfisema pulmonar. Bocio nodular endotorácico. Ateromatosis aortocoronaria.